TC de tórax

Descripción de hallazgos:
Disminución del líquido y gas periesofagica, persiste el hallazgo que sugiere una comunicación hacia la cavidad pleural derecha, Disminución del derrame pleural derecho y aparición de burbujas de gas en el espesor de este. Disminución de derrame pleural izquierdo, actualmente con derrame laminar. Reabsorción del neumomediastíno y enfisema de partes blandas en el cuello. Tubos de drenaje periesofágico en relación a la colección. Sonda enteral. Catéter venoso yugular derecho con extremo distal en vena cava superior. Árbol traqueo-bronquial principal permeable con algunas secreciones bronquiales. Pequeño traqueocele posterolateral derecho. Pulmones hipoinsuflados, persisten atelectásias pasivas de ambos lóbulos inferiores, de predominio a derecha, El resto de las alteraciones descritas en los lóbulos superiores sin cambios. Corazón y grandes vasos mediastínicos, sin cambios. Linfonodos mediastínicos y perihiliares derechos, levemente aumentados de tamaño, sin cambios.

Impresión:
Perforación del esófago torácico distal conocida, con menor cantidad de líquido y gas periesofágico. Signos sugerentes de comunicación a la cavidad pleural derecha. Disminución del derrame pleural bilateral. Leve neumotórax derecho en el espesor del derrame. Resto sin cambios significativos.